Tomografía computada de tórax
Descripción de hallazgos: Árbol tráqueo-bronquial principal permeable. Grandes vasos mediastínicos de trayecto y calibre normal. No se observa nódulos pulmonares. No se observa derrame pleural. No se observan adenopatías mediastínicas Corazón de tamaño normal. No se observan lesiones óseas torácicas.
Impresión: Examen sin hallazgos patológicos.